Tomografía computada de tórax
Hallazgos: El examen muestra recambio de la aorta ascendente, sin colecciones ni dilataciones aneurismáticas en torno a los sitios anastomóticos. Las arterias coronarias se presentan permeables, sin alteraciones en sus segmentos proximales. En el mediastino no se observa colecciones ni otras alteraciones. Corazón y arteria pulmonar son de calibre normal. Campos pulmonares bien expandidos. Imagen quística aislada en el lóbulo inferior derecho. Los diámetros de la aorta son: porción ascendente 32 mm, arco 25 mm y porción descendente 25 mm. Troncos supraaórticos de calibre conservado. Incidentalmente se ve aumento difuso del tamaño de la tiroides.
Impresión: Control de recambio de aorta ascendente, satisfactoria. Bocio.